Tomografía computada de tórax
Antecedentes clínicos de neumonía multifocal en tratamiento por influenza. Observación neumonía en organización. Se dispone de tomografía computada previa del 26 de mayo del 2019 para comparar. Hallazgos. Tráquea y bronquios de calibre normal, permeables. Incremento de tamaño y densidad de múltiples áreas de consolidación periférica y peribroncovasculares, la de mayor tamaño en el lóbulo inferior izquierdo, conservando la misma distribución. Áreas seudonodulares sin variación. No se observa nuevos focos de condensación ni migración de focos condensantes. No se ha agregado derrame pleural. Corazón de tamaño normal. Calcificaciones en arterias coronarias. Arteria pulmonar de calibre normal. Aorta calibre y trayecto normales. Troncos vasculares supraaórticos de calibre normales. No se han agregado adenopatías en mediastino ni lesiones óseas.
Impresión: Incremento de tamaño y densidad de focos de consolidación pulmonares bilaterales, de similar distribución respecto del control previo. Resto sin cambios.